INFORME DE TC DE TÓRAX

HALLAZGOS:
Árbol traqueobronquial principal permeable. No se observan focos de condensación ni nódulos. Superficies pleurales y pericárdica sin alteraciones. Corazón de tamaño normal. Calcificaciones en los velos de la válvula aórtica. Arteria pulmonar mide 23 mm. Dilatación de la aorta ascendente, mide 48 mm. Arteria subclavia derecha aberrante, variante anatómica. Placas calcificadas en arco aórtico y aorta descendente. Menor calibre de la vena yugular izquierda, pudiera reflejar secuela de trombosis. No se observan linfonodos mediastínicos mayores a 10 mm. Tiroides aumentada de tamaño con pequeño nódulo a izquierda. Esqueleto torácico sin lesiones de aspecto agresivo. Foco de enostosis de hasta 6 mm en tercio medio de 3° y 7° costillas derechas. Fractura de la plataforma superior del cuerpo vertebral L2.

IMPRESIÓN:
Dilatación de aorta ascendente. Leve ateromatosis calcificada aórtica. Bocio nodular.